TOMOGRAFÍA COMPUTADA DE TÓRAX
HALLAZGOS: Cambios post quirúrgicos de lobectomía inferior derecha. Árbol traqueo-bronquial principal permeable. No han aparecido focos de condensación ni nódulos pulmonares sospechosos. Ha disminuido de tamaño el trombo en el remanente de la arteria para el lóbulo inferior derecho. Superficies pleurales y pericardio sin alteraciones. Corazón de tamaño normal. El tronco de la arteria pulmonar de calibre normal, mide 27 mm. Aorta ascendente dilatada, mide 40 mm. Ateromatosis aórtica y en el origen del tronco braquiocefálico y arteria subclavia izquierda. Leve dilatación de arterias bronquiales derechas. No se observan adenopatías mediastínicas, hiliares ni axilares según criterio de tamaño. Esqueleto torácico sin lesiones óseas de aspecto agresivo. Espondilosis dorsal.
IMPRESIÓN: Examen sin evidencias de diseminación torácica. Trombosis del remanente de la arteria para el lóbulo inferior derecho, de menor tamaño que en examen previo. Ateromatosis aórtica y de vasos supraaórticos. Dilatación de aorta ascendente.